Tomografía computada de tórax
Hallazgos: Se logra adecuado contraste a nivel de arteria pulmonar y sus ramas segmentarias. Defectos de llene endoluminal compatibles con trombos en ambas arterias interlobares y segmentarias para el segmento apicoposterior del lóbulo superior izquierdo, lateral del lóbulo medio y basales de ambos lóbulos inferiores. Arteria pulmonar de calibre normal, mide hasta 28 mm de diámetro máximo. La relación ventrículo derecho - ventrículo izquierdo es menor a 1 y no se observa desviación del tabique interventricular hacia la izquierda. Aorta toráxica y troncos arteriales supra aórticos de calibre normales y permeables. Corazón de tamaño normal, sin derrame pericardico. Árbol tráqueo-bronquial principal de calibre normal y permeable. Pulmones bien insuflados. Bandas atelectásicas basales bilaterales. En los segmentos basal posterior y lateral del lóbulo inferior derecho se observa opacidad en vidrio esmerilado. No se observa neumotórax. Leve derrame pleural a derecha. No se observa linfonodos mediastínicos mayores a 10 mm.
Impresión: Signos de tromboembolismo pulmonar multisegmentario y de arterias interlobares, sin signos de sobrecarga ventricular, con opacidad basal derecha que podría corresponder a infarto. Leve derrame pleural derecho. Bandas atelectásicas bibasales.